Informe de TC de tórax

Hallazgos:
Traquea y bronquios principales permeables. Pulmones expandidos, con una cicatriz retráctil periférica en el lóbulo superior derecho segmento apical, moderado enfisema de distribución centro-lobulillar, asimétrica con predominio en los lóbulos superiores. Leve engrosamiento difuso de las paredes bronquiales hacia los lóbulos inferiores. No hay focos de consolidación. No hay derrame pleural ni pericárdico. Corazón y estructuras del mediastino de calibre y trayecto normales, adenopatías mediastínicas en ubicación subaórtica, hilio pulmonar derecho y subcarinales, de entre 8 y 9 mm, no confluentes, inespecífico. Aorta torácica de calibre normal, con algunas calcificaciones parietales. No observo alteraciones en la estructura ósea.

Impresión:
Ateromatosis de la aorta torácica. Moderado enfisema pulmonar.